TC DE TÓRAX
ANTECEDENTES: LES. Se compara con tomografía del 2018.
HALLAZGOS: Tráquea y bronquios principales permeables. No se observan focos de condensación pulmonar. Tampoco nódulos pulmonares sospechosos. Superficie pleural sin alteraciones. Corazón de tamaño normal. Engrosamiento difuso del pericardio de hasta 3 mm. No se observan hallazgos sugerentes de constricción. Grandes vasos mediastínicos de trayecto y calibre normales. No se observan linfonodos mediastínicos ni hiliares aumentados de tamaño. No se identifican lesiones óseas traumáticas ni de aspecto agresivo. Incidentalmente se observa una nefrolitiasis no obstructiva de 1 mm en el riñón derecho.
IMPRESIÓN: Engrosamiento pericárdico sin cambios.